Hallazgos: Árbol tráqueo-bronquial principal permeable. No se observa imágenes de condensación ni nódulos sospechosos. Opacidades reticulares subpleurales en los lóbulos inferiores. Quiste pulmonar de 16 mm en el segmento superior del lóbulo inferior derecho. Superficies pleurales y pericardio sin alteraciones. Corazón de tamaño normal. Ateromatosis aórtica y de troncos supraaórticos. Grandes vasos mediastínicos de calibre y trayecto normal. No se observa linfonodos mediastínicos mayores a 10 mm. No se observa lesiones traumáticas ni destructivas en el esqueleto torácico.
Impresión: Retículo bibasal, que puede estar en contexto de enfermedad pulmonar intersticial inicial. Ateromatosis aórtica. Quiste pulmonar derecho, inespecífico.